Tomografía computada de tórax

Descripción de hallazgos:
Vía aérea principal permeable. Ascenso de la cúpula frénica derecha. No se observa focos de condensación ni nódulos sospechosos. Bandas atelectásicas del lóbulo inferior derecho y lóbulo medio, sin cambios. Han aparecido opacidades en vidrio esmerilado peribronquiales en el lóbulo superior derecho. No se observa derrame pleural. Corazón de tamaño normal. Algunas calcificaciones coronarias. No se observa derrame pericárdico. Grandes vasos mediastínicos de trayecto y calibre normal. Pequeñas calcificaciones parietales de la aorta. Reservorio de quimioterapia en plano subcutáneo de la región pectoral derecha, con extremo distal en unión cavo atrial. Adenopatía de la cadena mamaria interna derecha en la región inferior de mayor tamaño, mide 8 mm y medía de 5 mm. La adenopatía paracardíaca, mide 8 mm. Esqueleto torácico sin lesiones traumáticas ni destructivas. Pequeña hernia hiatal por deslizamiento. Tiroides aumentada de tamaño, con nódulos bilaterales. Nódulo de 7 mm sólido en el tejido adiposo subcutáneo profundo de la región submamaria izquierda, inespecífico y sin cambios. Pequeña imagen con densidad de tejido adiposo en músculos escapulares derechos, posiblemente lipoma.

Impresión:
Adenopatía de la cadena mamaria interna derecha y paracardiaca de mayor tamaño. Aparición de opacidades en esmerilado peribronquiales superiores derechas de aspecto inflamatorio. Resto del estudio sin cambios.